TC de tórax
Descripción de hallazgos: Tráquea y bronquios fuentes permeables. Disminución de calibre de los bronquios para los lóbulos inferiores por compresión extrínseca dada por adenopatías hiliares, que han aumentado respecto a estudio previo. Actualmente miden 30 mm a derecha y 43mm a izquierda respectivamente (previamente medían 28 y 34 mm) Adenopatías mediastínicas bilaterales, algunas con centro hipodenso, que han aumentado de tamaño. A modo de ejemplo: Adenopatías paratraqueal inferior derecha de 14 mm (previo 11 mm) Adenopatías paratraqueal inferior izquierda de 21 mm (previo de 14 mm) No se observa imágenes de condensación. Enfisema centroacinar y paraseptal bilateral. Numerosos nódulos pulmonares bilaterales algunos de mayor tamaño respecto al examen previo. A modo de ejemplo: - Segmento lateral del lóbulo medio (imagen 181) : 18 mm (previo 10 mm) - Segmento anterior del lóbulo superior izquierdo: 16 mm (previo 14 mm ) - Segmento lingular inferior: 27 mm (previo 17 mm). No se observa derrame pleural ni neumotórax. Grandes vasos mediastínicos de trayecto conservado. Placas de ateromas calcificadas aórticas. Corazón aumentado de tamaño, con crecimiento de cavidades derechas y de aurícula izquierda.
Impresión: Control Ca renal etapa IV, con aumento de tamaño de los nódulos pulmonares y adenopatías mediastínicas. Ateromatosis aórtica. Cardiomegalia. Enfisema pulmonar.